Tomografía computada de tórax

Hallazgos:
Árbol tráqueo-bronquial principal permeable. Arteria pulmonar de trayecto y calibre conservado. Aorta torácica levemente dilatada a nivel de aorta ascendente, mide 40 mm, con placas de ateroma calcificadas parietales. Calcificaciones en arterias coronarias. Como variante anatómica se identifica arteria subclavia derecha aberrante. Pulmones hipoinsuflados, con áreas parcheadas de densidad en vidrio esmerilado bilateral, de carácter inespecífico. No se observan imágenes de condensación. Nódulos pulmonares bilaterales, todos menores de 3 mm. Derrame pleural izquierdo loculado de leve cuantía, asociado a una calcificación de 10 mm. Imágenes de engrosamiento pleural inespecificas a derecha. Linfonodos mediastínicos menores de 10 mm. Corazón de tamaño aumentado con leve derrame pericárdico.

Impresión diagnóstica:
Derrame pleural izquierdo loculado leve. Imágenes de engrosamiento pleural inespecíficos.